Tomografía computada de tórax

Hallazgos:
Examen técnicamente adecuado, con buena opacificación del tronco pulmonar y sus ramas principales, no identificando defectos de llenado sugerentes de trombosis. Dilatación del tronco pulmonar, mide 33 mm. Aorta torácica ascendente de calibre en el límite normal alto, mide hasta 40 mm. Leve dilatación de la aorta torácica ascendente proximal que mide 32 mm. Presenta placas de ateroma mixtas, sin estenosis significativa. Corazón de tamaño normal, con adecuada relación VD/VI. No se identifican linfonodos mediastínicos ni hiliares aumentados de tamaño. Derrame pleural laminar derecho y moderado izquierdo, este último con densidad líquida, sin signos de loculación y de mayor cuantía respecto a estudio previo. No se observa derrame pleural derecho ni pericárdico. Tráquea y bronquios principales permeables. Han aparecido focos de vidrio esmerilado comprometen principalmente el lóbulo superior derecho de predominio peribroncovascular con escasos nódulos periféricos. En lóbulos inferiores también se observan algunas opacidades en vidrio esmerilado e imágenes de relleno alveolar entre las lesiones quísticas. Banda atelectásica lingular y en ambas bases que han aumentado. Numerosas bronquiectasias, bronquioloectasias y quistes subpleurales, limitadas a las bases pulmonares como elementos de fibrosis y que no han variado. Ascitis visualizada en este estudio, al menos de moderada cuantía. Fractura en cuña del cuerpo vertebral de T6 y costales bilaterales sin cambios.

Impresión:
Examen sin evidencia de tromboembolismo pulmonar. Opacidades pulmonares bilaterales, con predominio del vidrio esmerilado, que impresionan de origen inflamatorio infeccioso. Derrame pleural izquierdo moderado. Dilatación del tronco pulmonar, lo que puede traducir hipertensión pulmonar. Enfermedad pulmonar intersticial fibrosante estable. Dilatación de la aorta ascendente y descendente. Ateromatosis aórtica. Ascitis moderada.